Hallazgos: Traquea y bronquios principales permeables y de calibre normal. Enfisema centrolobulillar y paraseptal mayor en las regiones superiores de ambos pulmones con una bula en el ápice del pulmón derecho de 4,5 cm. No se observan focos de condensación ni nódulos pulmonares. Grandes vasos de configuración y calibre conservado. Ateromatosis aórtica y de arterias coronarias. Corazón de tamaño normal. No se observa linfonodos hiliares o mediastínicos aumentados de tamaño. Glándulas suprarrenales normales. Lesion hipodensa hepatica de aspecto quistico.
Impresión diagnóstica: Enfisema pulmonar. Ateromatosis aórtica y de arterias coronarias.